Tomografía computada de tórax

Hallazgos:
Árbol traqueo- bronquial principal permeable. Ascenso del hemidiafragma derecho. Opacidades reticulares bilaterales de distribución periférica, sin claro gradiente ápico-basal, asociado a tenue vidrio esmerilado y bronquiolectasias por tracción. No se observa panal. No se observan imágenes de condensación ni nódulos mayores a 4 mm. Corazón de tamaño normal. No se observa derrame pericárdico. Grandes vasos mediastínicos de trayecto y calibre normales. Linfonodos paratraqueales derechos superiores e inferiores, subaórticos, prevasculares y paraesoágicos, de hasta 12 mm. No se observa derrame pleural. No se observa lesiones óseas traumáticas ni destructivas. Pequeña hernia hiatal por deslizamiento.

Impresión diagnóstica:
Enfermedad pulmonar difusa con fibrosis, con patrón de posible UIP. Adenopatías mediastínicas, de carácter inespecífico.